TOMOGRAFÍA COMPUTADA DE TÓRAX

ANTECEDENTES:
Control de salud.

DESCRIPCIÓN DE HALLAZGOS:
Tráquea y bronquios permeables, de calibre conservado. Parénquima pulmonar sin focos de condensación ni nódulos sospechosos. No se observa derrame pleural. Aorta torácica y arteria pulmonar de calibre conservado. Corazón de tamaño normal. No se observan adenopatías hiliares o mediastínicas. Estructura ósea sin lesiones destructivas.

IMPRESIÓN:
Examen sin hallazgos significativos.